Informe de TC de tórax
Hallazgos: Arbol traqueobronquial principal permeable. Divertículo en tercio medio del esófago, con engrosamiento parietal de aspecto neoplásico en su base. Contacta con la pared posterior de la auricula izquierda, sin signos de invasión. Hernia hiatal, con contenido graso en su interior. No se observa nódulos pulmonares sopechosos. Pequeños nodulos pulmonares calcificados de aspecto benigno. No se observa derrame pleural. Grandes vasos mediastínicos de trayecto y calibre normal. Placa calcificada de aorta ascendente. Linfonodo subcarinal de 11 mm y cervical derecha de 11 mm.. Corazón de tamaño normal. Hemangioma vertebra L1. Espondilosis dorsal.
Impresión diagnóstica: Divertículo del tercio medio esofágico con engrosamiento parietal de aspecto neoplásico.